TC de tórax

Descripción de hallazgos:
Traquea y bronquios permeables. Secreciones en el bronquio fuente derecho. Parénquima pulmonar de estructura normal. Bandas atelectásicas en el lóbulo inferior derecho. Numerosos nódulos pulmonares bilaterales de distintos tamaños, que varían entre 3 y 7 mm. compatibles con metástasis. Superficies pleurales normales. La aorta ascendente mide 3,5 y la aorta descendente 2,6 cm. El tronco de la arteria pulmonar principal mide 2,7 cm. Corazón de tamaño normal. Pericardio sin alteraciones. Adenopatía periesofágica de 2 cm. Adenopatías retro crurales de hasta 2 cm. Gran masa abdominal. Metástasis hepáticas múltiples. Hidronefrosis izquierda.

Impresión:
Nódulos pulmonares bilaterales compatibles con metástasis. Adenopatía periesofágica y retrocrurales.